TC de tórax
Hallazgos: El tronco de la arteria pulmonar y sus ramas presentan adecuada opacificación tras la administración de medio de contraste. No se observa defectos de llenado endoluminales. El tronco de la arteria pulmonar mide 21 mm. de diámetro. Relación ventrículo derecho-izquierdo es menor a 1. Aorta torácica permeable. No se identifica linfonodos mediastínicos mayores de 10 mm. de diámetro. Corazón de tamaño conservado. No se identifica derrame pericárdico. Ateromatosis cálcica coronaria. Nódulo de 4 mm en el segmento lateral del lóbulo medio. Bandas atelectásicas subsegmentarias basales izquierdas. Leve derrame pleural izquierdo.
Impresión diagnóstica: Examen negativo para TEP. Nódulo pulmonar derecho, inespecífico. Derrame pleural izquierdo de carácter leve. Ateromatosis cálcica coronaria.